TC de tórax
Hallazgos: Árbol tráqueo-bronquial principal permeable. Han aparecido múltiples focos alveolares redondeados, mayores a derecha de predominio periférico y en lóbulos superiores, algunos en el lóbulo superior derecho con pequeñas imágenes aéreas en el centro que sugieren cavitación. Atelectasias bibasales vistas en examen previo. Derrame pleural laminar izquierdo. No se observa neumotórax. Sonda enteral con su extremo distal infradiafragmático. No se observa linfonodos mediastínicos aumentados de tamaño. Corazón de tamaño normal. No se observa derrame pericárdico. Catéter central derecho con su extremo distal en aurícula derecha. Grandes vasos mediastínicos de calibre y trayecto normal. Sonda enteral avanzada abdomen. Material de osteosíntesis en columna dorsal y compromiso osteolítico de columna dorsal inferior sin cambios significativos. También se observa imágenes osteolíticas en relación con la articulación glenohumeral.
Impresión: Compromiso nodular pulmonar bilateral que por sus características sugiere embolias sépticas. Resto sin cambios significativos.